Tomografía computada de tórax

Hallazgos:
En la cavidad residual del hemitórax izquierdo, la lesión quística ya conocida, se observa de menor tamaño, presenta un diámetro de 66 mm (previo 77 mm), contorno bien delimitado y discreta mayor calcificación de su pared. Adyacente y extendiéndose hacia el mediastino se observa una segunda lesión quística, que actualmente mide 51mm (previo 57 mm), contacta la arteria pulmonar derecha, desplazada y comprime levemente la tráquea. Las otras dos lesiones quísticas adyacentes y caudales a la lesión de mayor también han disminuido de volumen; la que contacta la pared del VI actualmente mide 10 mm (antes 12mm) y la localizada en relación a la superficie diafragmática mide 30 mm (antes 39mm). No han aparecido nuevas lesiones quísticas. Neumectomía izquierda, con mediastino desplazado ipsilateral y ascenso del hemidiafragma en forma secundaria. Aorta y arteria pulmonar de calibre conservado. Corazón de tamaño normal. Pericardio fino, sin derrame. Tráquea de leve menor calibre en el tercio medio por compresión del quiste, sin signos de infiltración. Pulmón derecho sin imagen de condensación. Múltiples micronódulos en el lóbulo medio, la mayoría calcificados, sin cambios respecto estudio previo. No se observa derrame pleural. Fracturas antiguas de arcos costales posteriores izquierdos, posiblemente en contexto postquirúrgico. Fractura consolidada del arco posterior de la sexta costilla izquierda, no presente en estudio previo. Suturas metálicas esternales.

Impresión diagnóstica:
Neumonectomía izquierda. Lesiones quísticas en la cavidad residual izquierda y en mediastino compatibles con quiste hidatídico, de menor tamaño respecto a estudio previo. Fractura antigua de la sexta costilla izquierda. Resto sin cambios.